Tomografía computada de tórax

Antecedentes:
Seminoma con compromiso retroperitoneal tratado, seguimiento. Se compara con examen de septiembre de 2017.

Hallazgos:
Vía aérea principal permeable. No se observa focos de condensación. Pequeños nódulos de 3 mm en lóbulo superior derecho y lóbulo medio, sin cambios. No han aparecido otros nódulos. Leve enfisema pulmonar paraseptal y centrolobulillar. Tenues densidades micronodulares en vidrio esmerilado periféricas en los lóbulos superiores, con aspecto de bronquiolitis respiratoria en relación con hábito tabáquico. Superficie pleural lisa, sin derrame. Grandes vasos del mediastino permeables y de calibre normal. Corazón de tamaño normal. No se observa derrame pericárdico. Pequeñas calcificaciones en arteria coronaria DA. Linfonodos mediastínicos de tamaño normal. Esqueleto torácico sin lesiones infiltrativas.

Impresión:
Examen sin cambios significativos.